Tomografía computada de tórax

Hallazgos:
Árbol traqueo-bronquial principal permeable, con algunas impactaciones mucosas en la vía aérea periférica. Persisten sin cambios los nódulos del segmento basal posterior del lóbulo inferior derecho, uno sólido de 3 mm (imágenes 228) y otro calcificado de 4 mm (imagen 250). Ha aparecido un nódulo subsólido de 17 mm en el segmento anterior del lóbulo superior derecho (imagen 119). Tres nódulos sólidos en el segmento basal anterior del lóbulo inferior derecho, en la superficie diafragmática, mide en 6, 3 y 4 mm (imagen 252) y previamente medían 3 y 4 mm. Persisten sin cambios los nódulos sólidos del segmento ápico-posterior del lóbulo superior izquierdo de 3 mm (imagen 64) y otro en el segmento superior del lóbulo inferior izquierdo de 8 mm (imagen 96). Leve derrame pleural izquierdo. No se observa focos de condensación. Leve derrame pericárdico, no visualizado en estudio previo. Corazón de tamaño normal. Ateromatosis cálcica coronaria. Leve dilatación del tronco de la arteria pulmonar, mide 31 mm. Resto de grandes vasos mediastínicos de trayecto y calibre normales. Ateromatosis cálcica aórtica y supraaórtica. Linfonodos mediastínicos de tamaño conservado, algunos calcificados. No se observa lesiones óseas infiltrativas. Desviación dorsolumbar de columna levoconvexa. Costillas cervicales bilaterales, como variante anatómica. Tiroides presenta nódulos y aumento de tamaño, similar a estudio previo.

Impresión diagnóstica:
Leve aumento de tamaño de los nódulos pulmonares basales derechos y estabilidad de los restantes nódulos. Aparición de un nódulo subsólido en lóbulo superior derecho, inespecífico, se sugiere controlar. Leve derrame pleural izquierdo y leve derrame pericárdico, no presentes en examen previo. Ateromatosis aortocoronaria. Bocio nodular.